TC de tórax

Hallazgos:
Vía aérea principal permeable. No se observa focos de condensación ni nódulos pulmonares sospechosos. Atelectasia subsegmentaria en LM. No se observa derrame pleural. Grandes vasos mediastínicos de calibre normal. Corazón de tamaño normal. No se observa linfonodos mediastínicos aumentados de tamaño. Fracturas del octavo y noveno arcos costales izquierdos en su aspecto lateral, no desplazadas, con signos de consolidación en evolución. No se observa otras lesiones óseas traumáticas ni destructivas.

Impresión:
Fracturas costales izquierdas con signos de consolidación en evolución. Resto sin hallazgos significativos.